INFORME DE TC DE TÓRAX
HALLAZGOS: Vía aérea principal permeable. Traqueostomía bien posicionada. Leve disminución de las atelectasias bibasales. No se observa condensaciones ni nódulos sospechosos. Derrame pleural laminar izquierdo. Grandes vasos mediastínicos permeables y de calibre normal. Corazón de tamaño normal, sin derrame pericárdico. No se identifica adenopatías mediastínicas. Dos sondas enterales con extremo distal infradiafragmático. Catéter yugular derecho con extremo distal en vena cava superior y catéter central subclavio izquierdo con extremo distal en aurícula derecha. Esqueleto torácico sin lesiones traumáticas o infiltrativas.
IMPRESIÓN: Atelectasias bibasales, de leve menor cuantía. Derrame pleural laminar izquierdo.